INFORME DE TC DE TÓRAX
DESCRIPCIÓN DE HALLAZGOS: Árbol traqueo-bronquial principal permeables. No se observa engrosamiento parietal esofágico. No se observa neumomediastino ni colecciones liquidas en mediastino posterior. Atelectasias subsegmentarias basales posteriores. Nódulo pulmonar sólido, ovalado de 5 mm, en el segmento basal-anterior del lóbulo inferior derecho (Serie 1, imagen 228). Nódulo pulmonar subsolido de 6 mm en el segmento posterior del lóbulo superior derecho (Serie 1, imagen 158) Nódulo calcificado de 5 mm en segmento lateral del lóbulo medio (Serie 1, imagen 231) de aspecto benigno. Nódulo pericisural izquierdo poligonal y otro adosado a la pleura diafragmática con aspecto de linfonodos. Corazón de tamaño normal. Pericardio fino. Grandes vasos mediastínicos de trayecto y calibre conservados. Pequeñas placas de ateroma parcialmente calcificadas aórticas. No se observa linfonodos mediastínicos aumentados de tamaño. Secuela de fractura antigua en el arco 5° arco costal posterior derecha
IMPRESIÓN DIAGNÓSTICA: Sin evidencias sugerentes de hematoma o perforación esofágica. Nódulo pulmonar sólido derecho, de aspecto benigno Nódulo pulmonar subsólido derecho, se sugiere controlar en un intervalo de 6 a 12 meses Leve ateromatosis cálcica.